TOMOGRAFÍA COMPUTADA DE TÓRAX
HALLAZGOS: Árbol traqueo-bronquial principal permeable. Alteración pulmonar difusa caracterizada por panalización y retículo parcheados de predominio subpleural, con vidrio esmerilado en éstas mismas áreas, asociado a bronquiectasias y bronquioloectasias, con mayor compromiso del pulmón derecho, sin gradiente apicobasal. Superficies pleurales y pericardio sin alteraciones. Grandes vasos mediastínicos de trayecto y calibre normales, arteria pulmonar de 24 mm. Corazón de tamaño normal. Se observan múltiples adenopatías mediastínicas paratraqueales derechas, subcarinales y hiliar derecha, de hasta 13 mm. Fractura costal desplazada de octavo arco posterolateral derecho.
IMPRESIÓN: Enfermedad pulmonar difusa fibrosa , de patrón consistente con UIP.